Hallazgos:
Examen técnicamente adecuado, con buena opacificación de la arteria pulmonar y sus ramas. Se identifican defectos de llene en el árbol arterial pulmonar compatibles con trombos, en arteria interlobar derecha, con extensión a ramas para los segmentos basal anterior, lateral y posterior, Tronco de la arteria pulmonar de 27 mm de diámetro. Cámaras cardiacas de tamaño conservado, con relación VD/VI < 1. No se observan linfonodos mediastínicos aumentados de tamaño. Árbol traqueo-bronquial principal permeable. Pulmones adecuadamente insuflados, con dos opacidades de márgenes irregulares, de hasta 15mm en segmento basal lateral derecho. Escasa cantidad de derrame pleural derecho.Discreta atelectasia pasiva en banda.

Impresión diagnóstica:
Signos de tromboembolismo pulmonar derecho. Opacidades en la base derecha, inespecíficas, podrían estar en contexto de infarto pulmonar.